Hallazgos:
Árbol traqueo-bronquial principal permeable. Algunas secreciones en tráquea y bronquio principal derecho. No se observa imágenes de condensación. Atelectasias subsegmentarias bibasales. Nódulos de 3 mm ubicados en el segmento superior del LID. (Imagen 169) y en el segmento lateral del lóbulo medio (imagen 184, serie 1). Otro nódulo pulmonar sólido de 9 mm ubicado en el segmento apicoposterior del LSI. No se observa otros nódulos pulmonares. Derrame pleural laminar bilateral. Corazón de tamaño conservado. Tronco de la arteria pulmonar se encuentra dilatado, mide 32 mm. Resto de vasos de calibre y trayecto normales. Ateromatosis cálcica aortica, de vasos supraaórticos y de arterias coronarias. Calcificación de válvula aórtica y anillo mitral. Linfonodos cervicales inferiores izquierdos levemente aumentados de tamaño. Linfonodos retrocrurales de hasta 8 mm. Imágenes escleróticas costales con caracteres de focos de enostosis. Resto de esqueleto torácico sin lesiones traumáticas ni infiltrativas evidentes. Imagen de aspecto quístico de 13 mm ubicada en el riñón izquierdo.

Impresión:
Nódulos pulmonares bilaterales de carácter indeterminado. Derrame pleural laminar bilateral. Pequeñas adenopatías cervicales inferiores y retrocrurales. Dilatación del tronco de la arteria pulmonar. Ateromatosis aortocoronaria.